TC de tórax
Descripción de hallazgos: La aorta torácica es de calibre normal. El máximo diámetro de la aorta ascendente es de 3,3 cm y de la aorta descendente de 2,9 cm. Placas de ateroma, algunas de ellas calcificadas en la pared aórtica que no disminuyen significativamente el calibre vascular. No se observan úlceras. Los vasos supraaórticos también muestran placas de ateroma pero sin disminución significativa del calibre. La carótida izquierda y el tronco arterial innominado nacen como un tronco común lo que corresponde a una variante. Arterias vertebrales permeables. Corazón de tamaño normal. Ateromatosis cálcica de arterias coronarias. Linfonodos hiliares y mediastínicos de tamaño normal. En el parénquima pulmonar no se observan focos de condensación ni nódulos. Leve enfisema paraseptal y centrolobulillar en las regiones superiores.
Impresión diagnóstica: Ateromatosis aórtica y arterias coronarias. Enfisema pulmonar.